Informe de TC de tórax

Hallazgos:
Árbol traqueo-bronquial principal permeable. Pulmones adecuadamente insuflados, sin imágenes de condensación ni nódulos. Superficies pleurales y pericardio sin alteraciones. Corazón de tamaño normal. Grandes vasos mediastínicos de trayecto y calibre normales. No se observan linfonodos mediastínicos aumentados de tamaño. Pequeño resalte de la cortical de la costilla n°5 en su aspecto lateral compatible con fractura no desplazada. Resto del esqueleto torácico sin lesiones traumáticas ni infiltrativas evidentes. Nódulo tiroideo izquierdo de 18 mm parcialmente calcificado. Hígado de tamaño, forma y densidad normales. No observo vesícula biliar. Vía biliar de calibre normal. Páncreas, bazo y suprarrenales de tamaño normal. Riñones bien posicionados en el decúbito, son de forma y tamaño normal con adecuado grosor del parénquima. No hay signos de hidronefrosis ni colecciones perirrenales. Cálculo de 3 mm en el grupo caliciario superior del riñón izquierdo, no obstructivo. Riñón derecho sin litiasis. Uréteres sin cálculos. Vejiga parcialmente distendida, sin cálculos. Estómago intestino delgado y colon de calibre normal. Flebolitos pelvianos. Apéndice cecal de calibre normal, sin alteraciones del tejido adiposo adyacente. No se observan linfonodos mayores de 10 mm ni liquido peritoneal.

Impresión:
Fractura de la 5ta costilla derecha no desplazada. Nódulo tiroideo izquierdo parcialmente calcificado. Complementar estudio con ecografía tiroidea Nefrolitiasis izquierda no obstructiva.